Informe de TC de tórax
Hallazgos: Tubo traqueal con extremo distal a 42 mm de la carina. Contenido endoluminal en bronquios fuentes e interlobares con oclusión de algunos bronquios segmentarios basales de ambos lóbulos inferiores. Engrosamiento de las paredes bronquiales en forma difusa con impactaciones mucosas. Tenues opacidades en vidrio esmerilado y pequeñas condensaciones periféricas posteriores de ambos lóbulos inferiores y língula. Leve enfisema paraseptal y moderado centroacinar. Vidrio esmerilado subpleural asociado a áreas quísticas en segmento posterior y apicoposterior de lóbulos superiores y segmentos superiores de lóbulos inferiores. Nódulos centrolobulillares de predominio en LSI. No se observa nódulos sospechosos evidentes. Derrame pleural laminar derecho. Corazón de tamaño normal. Moderado derrame pericárdico. Calcificaciones coronarias. Grandes vasos mediastínicos de trayecto y calibre normal. Placas calcificadas parietales aorticas y en troncos supraaórticos. Adenopatía paratraqueal inferior derecha de 10 mm. No se observa lesiones óseas de aspecto agresivo. Secuelas de fracturas costales anteriores bilaterales aisladas, no desplazadas.
Impresión: Signos de neumonía aspirativa con contenido endoluminal en el árbol bronquial de ambos lóbulos inferiores. Moderado enfisema pulmonar y algunos signos de neumonía descamativa asociados al hábito tabáquico, de mayor extensión respecto a estudio previo. Derrame pleural laminar derecho. Moderado derrame pericárdico. Adenopatía paratraqueal, de aspecto reactivo. Ateromatosis aortocoronaria y supraaórtica.